TOMOGRAFÍA COMPUTADA DE TÓRAX

HALLAZGOS:
Arteria pulmonar permeable y de calibre normal, no se observa trombos en sus ramas principales. Aorta torácica de calibre normal, permeable, sin flap de disección, hematoma parietal ni cambios inflamatorios. Orígenes de los troncos supraaórticos, tronco celíaco, arteria mesentérica superior y arterias renales permeables y de configuración habitual. Porción visible de las venas yugulares internas, subclavias, braquiocefálicas y venas cavas superior e inferior permeables y de calibre normal, sin trombos parietales. Corazón de tamaño normal, no se observa trombos ni nódulos intracavitarios. Pequeña imagen cálcica lineal a nivel de la desembocadura de la vena cava inferior en la aurícula derecha, inespecífica. No se observa derrame pericárdico. No se observa adenopatías ni derrame pleural. Leve aumento difuso de tamaño de la glándula tiroides, con algunos linfonodos infra tiroideos levemente aumentados de tamaño. Vía aérea principal permeable, engrosamiento difuso de las paredes bronquiales. No se observa focos de condensación ni nódulos de aspecto sospechoso. Esqueleto torácico sin lesiones destructivas. Aumento difuso de la densidad ósea, posiblemente en contexto de nefropatía crónica. Calcificaciones en el lóbulo hepático derecho, inespecíficas.

IMPRESIÓN DIAGNÓSTICA:
Angiotc de tórax sin hallazgos significativos.